TC DE TÓRAX

ANTECEDENTES CLÍNICOS:
Disnea en el estudio. Se dispone estudio previo del 18-6-19 para comparar.

HALLAZGOS:
Vía aérea principal permeable. Se observa múltiples focos de condensación y de vidrio esmerilado parcheados peribroncovasculares de predominio perihiliar y en los lóbulos superiores, los cuales han aumentado significativamente respecto a previo. Atelectasia del lóbulo inferior izquierdo y bandas atelectásicas del lóbulo inferior derecho. No se observa derrame pleural. Pericardio fino. Corazón de tamaño normal. Tenues calcificaciones coronarias. Grandes vasos mediastínicos trayecto y calibre normal. El tronco de la arteria pulmonar mide 29 mm de diámetro. No se observa linfonodos mediastínicos aumentados tamaño. No se observa lesiones óseas traumáticas ni destructivas en el esqueleto torácico. Hepatoesplenomegalia. Drenaje biliar.

IMPRESIÓN:
Los focos de condensaciones y vidrio esmerilado bilaterales han aumentado significativamente respecto a previo, siendo sugerentes de causa infecciosa.